TC de tórax

Descripción de hallazgos:
Árbol tráqueo-bronquial principal permeable. Grandes vasos mediastínicos de trayecto y calibre normal. Pulmones bien insuflados, sin imágenes de condensación. No se observan nódulos sospechosos. Bandas atelectásicas subsegmentarias basales izquierdas Bula subpleural basal izquierda No se observa derrame pleural. No se observa linfonodos mediastínicos aumentados de tamaño. Corazón de tamaño normal. Hernia hiatal por deslizamiento. Aerobilia. Quiste renal derecho de 30 mm.

Impresión:
Examen sin imágenes sugerentes de neumonia. Hernia hiatal. Aerobilia. Quiste renal derecho